TC de tórax

Hallazgos:
Árbol traqueo-bronquial principal permeable. Disminución de volumen de ambos campos pulmonares, con ascenso del hemidiafragma derecho. Vidrio esmerilado de distribución predominante peribroncovascular asociado a bronquiectasias por tracción, con mayor compromiso en lóbulos inferiores y en menor medida en zonas medias, de similar cuantía y distribución al comparar con estudio previo. Escaso retículo en relación a las áreas de vidrio esmerilado. No se identifica panal. Algunas bronquioloectasias y quistes aéreos subpleurales en segmentos anteriores de ambos lóbulos superiores, que no han variado significativamente. No se observan imágenes de condensación ni nódulos sospechosos. No se observa derrame pleural ni pericárdico. Corazón de tamaño normal. Grandes vasos mediastínicos de calibre y trayecto normales. Tronco de la arteria pulmonar de 28 mm. No se observan linfonodos mediastínicos aumentados de tamaño. Esófago dilatado en sus tercios medio y distal. Esqueleto torácico sin lesiones infiltrativas ni destructivas evidentes. Secuelas de fractura de los arcos costales posteriores de la 10ª y 11ª costillas izquierdas.

Impresión diagnóstica:
Control de enfermedad pulmonar intersticial difusa asociada a colagenopatía con elementos de fibrosis, con patrón de NSIP fibrosante, estable. Dilatación esofágica.